TC DE TÓRAX

HALLAZGOS:
Árbol traqueobronquial principal permeable. No se identifican imágenes de condensación. Nódulo sólido poligonal en la cisura menor, de 4 mm, con aspecto de linfonodo intrapulmonar. Varios nódulos sólidos de 5 mm en el segmento lateral del lóbulo medio (174), de 4 mm en la periferia del segmento anterior del LSD (131), de 5 mm en el segmento basal lateral del LID (195), de 4 mm en la periferia del segmento anterior del LSI (118) y de 6 y 4 mm en los segmentos basales lateral y posterior del LII (208 y 173). Superficies pleurales y pericárdica sin alteraciones. Corazón de tamaño normal. Grandes vasos mediastínicos de calibre y trayecto conservado. Linfonodos calcificados hiliares y mediastínicos. No se identifica linfonodos mediastínicos mayores de 10 mm. Artrodesis cervical. Esqueleto torácico sin lesiones agresivas.

IMPRESIÓN:
Nódulos pulmonares bilaterales de naturaleza indeterminada.